Tomografía computada de tórax

Descripción de hallazgos:
Árbol tráqueo-bronquial principal permeable. Grandes vasos mediastínicos de trayecto y calibre normal. Pulmones poco insuflados, bandas atelectasicas bibasales y en segmento posterior del LSD. En estas condiciones no identifico nódulos. No se observa derrame pleural ni pericárdico. No se observa linfonodos mediastínicos aumentados de tamaño. Nódulo tiroideo de 4,3 mm de diámetro en lóbulo izquierdo Corazón de tamaño normal.

Impresión diagnóstica:
Nódulo tiroideo.